Tomografía computada de tórax
Hallazgos: Examen técnicamente adecuado, con buena opacificación de la arteria pulmonar y sus ramas. No se observan defectos de llene en el árbol arterial pulmonar compatibles con trombos agudos, patrón en mosaico vascular más evidente en segmentos basales laterales de ambos lóbulos inferiores Tronco de la arteria pulmonar de 30 mm de diámetro. Resto de los grandes vasos mediastínicos de trayecto y calibre normales. Ateromatosis parcialmente calcificada aórtica, de vasos supraaórticos y arterias coronarias. Cámaras cardiacas de tamaño conservado, con relación VD/VI < 1. No se identifica derrame pericárdico. Adenopatías en el ligamento pulmonar de hasta 13 mm e hiliares derechas, posiblemente reactivas. Vía aérea central permeable. Extenso vidrio esmerilado en todos los lóbulos pulmonares de predominio basal y periférico. Se asocia a pequeños focos de condensación subpleurales de predominio basal posterior derecho, con dilatación bronquial y tenue retículo periférico. No se observa derrame pleural ni neumotórax. Esqueleto torácico sin lesiones óseas de aspecto agresivo. Hígado de contornos algo nodulares con aumento del tamaño de las cisuras y disminución del tamaño del segmento IV. Bazo parcialmente visualizado, aumentado de tamaño, mide más de 14,5 cm en el eje longitudinal. Clips metálicos en lecho vesicular.
Impresión diagnóstica: Examen sin evidencias de tromboembolismo pulmonar agudo. Enfermedad intersticial con signos de fibrosis. El vidrio esmerilado podría traducir sobreinfección, con patrón indeterminado para COVID-19. Adenopatías del ligamento pulmonar e hilires derechas, posiblemente reactivas. Signos de daño hepático crónico asociado a esplenomegalia.